TOMOGRAFÍA COMPUTADA DE TÓRAX
DESCRIPCIÓN DE HALLAZGOS: Árbol traqueo-bronquial principal permeable. Pulmones sin imágenes de condensación. Atelectasias subsegmentarias en segmentos basales posteriores de lóbulos inferiores, con algunas bronquiectasias cilíndricas y bronquiolectasias aisladas. Pequeña nódulos pulmonares bilaterales menores, el mayor de ellos de ubicación subpleural, mide 5 mm en el segmento anterior del lóbulo superior derecho (imagen 124). Moderado enfisema pulmonar centrolobulillar. Lesiones nodulares subpleurales en relación a los lóbulos superior e inferior izquierdos, el de mayor tamaño mide 26 x 10 mm, adyacente a al arco posterior de la cuarta costilla, con signos de disrupción de la cortical. Corazón de tamaño normal. Grandes vasos mediastínicos de trayecto y calibre normales. Ateromatosis parcialmente calcificada aortocoronaria. Extenso compromiso de adenopático cervical inferior, mediastínico e hiliar bilateral, identificando también adenopatías periesofágicas retrocrurales, mamarias internas, paracardíacas, axilares y paravertebrales. En particular en el nivel cervical inferior derecho se identifica una masa de 36 x 32 mm y que rodea parcialmente a la arteria subclavia derecha y algunas sus ramas, además de comprimir la porción distal de la vena yugular interna y la confluencia yugulo subclavia obliterándolas. En el mediastino anterior se identifican múltiples masas adenopáticas con centro hipodenso de hasta 38 mm, sin un plano de clivaje evidente con el pericardio. Una de ellas comprime y desplaza la vena pulmonar superior y la orejuela izquierdas. Similar compromiso se observa derecha con compresión de la vena pulmonar superior de ese lado. Lesión esclerótica de contornos irregulares de 17 mm adyacente a la glenoides. Se identifica fracturas patológicas asociadas a masas de partes blandas en la cabeza de la cuarta y séptima costillas izquierdas, esta última de mayor tamaño con una masa asociada de 30 x 31 mm. Fractura no desplazada del arco posterior de la octava costilla izquierda, que impresiona también origen secundario. Fractura de la séptima costilla derecha Nódulos sólidos de hasta 25 mm en las partes blandas de la pared torácica. Tiroides de tamaño normal, con múltiples nódulos hipodensos bilaterales de hasta 11 mm.
IMPRESIÓN DIAGNÓSTICA: Extensas adenopatías y conglomerados adenopáticos cervicales inferiores, mediastínicos, hiliares y de la pared torácica, de aspecto secundario, con compresión de las estructuras vasculares descritas. Lesiones nodulares de aspecto neoplásico en la pared torácica izquierda, algunas con compromiso óseo secundario. Fracturas costales. Moderado enfisema pulmonar. Pequeños nódulos pulmonares bilaterales indeterminados.